Informe de TC de tórax
Hallazgos: El compromiso mediastínico permanece sin variaciones significativas y las adenopatías axilares no han variado significativamente. Los nódulos se distribuyen difusamente en ambos campos pulmonares especialmente en segmentos basales de los lóbulos inferiores y apicales de ambos pulmones. Los nódulos pulmonares de los segmentos basales del lóbulo inferior izquierdo han aumentado levemente en número y tamaño, con mayor confluencia de estos. En el segmento anterior del lóbulo superior izquierdo, el foco de condensación periférica no presenta cambios significativos. Grandes vasos de calibre normal. Corazón de tamaño normal. Calcificación aórtica Pericardio sin alteraciones. Vía venosa con extremo distal insinuado en aurícula.
Impresión: Enfermedad pulmonar multinodular, con aumento leve del compromiso pulmonar basal izquierdo al comparar con estudio previo de mayo. Compromiso mediastínico y axilar estable.